Informe de TC de tórax

Hallazgos:
Adecuado contraste de arteria pulmonar y ramas principales. Dilatación y defectos de llene en ramas arteriales pulmonares segmentarias y subsegmentarias basal posterior y basal lateral del lóbulo inferior derecho, compatible con trombos. Tronco de la arteria pulmonar de calibre normal. Corazón de tamaño conservado, con una relación VD-VI menor a 1. Aorta torácica de calibre normal. Linfonodos mediastínicos de tamaño normal. Linfonodos hiliares derechos de hasta 7 mm. Vía aérea principal permeable. Focos de condensación periféricos de base pleura y de densidad heterogénea en el lóbulo inferior derecho, rodeados de algunas opacidades en vidrio esmerilado. Atelectasias subsegmentarias en lóbulo inferior derecho. Derrame pleural laminar derecho.

Impresión:
Tromboembolismo pulmonar segmentario y subsegmentario derecho de aspecto agudo, sin signos de sobrecarga ventricular. Focos de condensación del lóbulo inferior derecho, compatibles con infarto - hemorragia pulmonar. Derrame pleural laminar derecho.